Informe de TC de tórax

Hallazgos:
Tráquea y bronquios principales permeables. Engrosamiento bronquial difuso de predominio en lóbulos inferiores. Pulmones hipoinsuflados. Persistencia del foco de condensación en el lóbulo medio con cavitación central y nivel hidroaéreo, de paredes bien definidas y que mide aproximadamente 28 x 38 x 30 mm, observándose de menor tamaño respecto a estudio previo. Disminución de las múltiples opacidades en vidrio esmerilado y de los focos de condensación de distribución peribroncovascular en ambos lóbulos inferiores, persistiendo algunas condensaciones en banda. Los restantes focos de opacidad en vidrio esmerilado en lóbulo medio, língula y en menor cuantía en ambos lóbulos superiores, también muestran leve disminución. No se han agregado nuevos focos de condensación. Atelectasias subsegmentarias bibasales. No se identifican nódulos pulmonares sospechosos. Leve derrame pleural derecho, el cual también ha disminuido significativamente con respecto estudio previo. Pericardio sin alteraciones. Grandes vasos mediastínicos de trayecto y calibre habituales. Escasas placas calcificadas en aorta descendente. Corazón de tamaño normal. Han disminuido de tamaño las adenopatías mediastínicas que actualmente son menores de 10 mm, persistiendo algunas adenopatías hiliares derechas de hasta 12 mm. Esqueleto torácico sin lesiones de aspecto infiltrativo ni destructivo evidentes. Cambios degenerativos a la columna dorsal. Algunos signos de daño hepático crónico, esplenomegalia de hasta 13 mm y algunas adenopatías. pericólicas en relación al colon ascendente de hasta 13 mm, sin cambios significativos.

Impresión:
Control de absceso pulmonar en lóbulo medio, de menor tamaño con respecto a estudio previo. Derrame pleural derecho, de significativa menor cuantía. También han disminuido los focos de relleno alveolar bibasales así como las opacidades en vidrio esmerilado bilaterales, de aspecto inflamatorio infeccioso. Disminución de tamaño de las adenopatías mediastínicas y persistencia de algunas adenopatías hiliares derechas, de aspecto reactivo. Signos de daño hepático crónico, esplenomegalia y adenopatías pericólicas derechas.